Hallazgos:
En ambos pulmones se observan bronquiectasias cilíndricas de pared engrosada que se asocian a algunos nódulos centro lobulillares, distribuidos en ambos pulmones. En el lóbulo medio y ambos lóbulos inferiores, mayor a izquierda, se observan focos de condensación compatibles con neumonia. Leve derrame pleural bilateral. Grandes vasos de configuración y calibre conservado. Corazón de tamaño normal. No se observan linfonodos hiliares o mediastinicos aumentados de tamaño. Glándulas suprarrenales normales. Vía venosa con extremo en vena cava superior.

Impresión diagnóstica:
Hallazgos compatibles con neumonia bilateral, asociado a leve derrame pleural. Bronquiectasis bilaterales.